Informe de TC de tórax

Hallazgos:
Grandes vasos mediastínicos de trayecto y calibre normal. Defecto de llene compatible con trombo en rama segmentaria basal posterior del lobulo inferior derecho. Calcificaciones parietales en aorta. Pulmones bien insuflados. Incontables nódulos y masas de contornos lobulados, homogéneas, con distribución al azar. Se eligen como lesiones target en torax un nodulo de 53 mm en la lingula y una adenopatía paratraqueal derecha de a lesión de 20 mm Bronquiectasias en lóbulo inferior izquierdo. No se observa derrame pleural. Linfonodos mediastínicos aumentados de tamaño, algunos con calcificaciones, siendo el mayor de ellos uno paratraqueal derecho de 22 mm.. Corazón de tamaño normal.

Impresión:
Masas multiples bilaterales sugerentes de metastasis. Adenopatías medisastínicas. TEP de arteria segmentaria pulmonar en lóbulo inferior derecho.